INFORME DE TC DE TÓRAX

HALLAZGOS:
Vía aérea principal permeable. No se observa focos de condensación. Atelectasia en banda en el segmento medial del lóbulo medio. Pequeño nódulo pulmonar periférico de 3 mm en el segmento apical del lóbulo superior derecho (87). Nódulos puntiformes calcificados en el lóbulo inferior derecho, benignos. No se identifica derrame pleural. Grandes vasos mediastínicos de calibre conservado. Corazón de tamaño normal, leve cantidad de líquido pericárdico. Calcificaciones en arterias coronarias. No se identifica adenopatías. No se observan lesiones óseas de carácter agresivo. Leve disminución difusa de la densidad hepática, compatible con esteatosis.

IMPRESIÓN:
Pequeño nódulo pulmonar del lóbulo superior derecho, de naturaleza indeterminada. Ateromatosis coronaria.